Tomografía computada de tórax
Descripción de hallazgos: Aorta permeable. Se mantiene sin cambios significativos el engrosamiento parietal circunferencial difuso de hasta 4 mm con aumento significativo de la captación del contraste, asociado a aumento de atenuación del tejido adiposo adyacente, que compromete a ambas arterias subclavias, particularmente la izquierda y a la aorta torácica en todo su trayecto, sin determinar sitios de estenosis. La aorta ascendente mide 41 mm de diámetro y la descendente 34 mm. No se aprecia compromiso parietal inflamatorio de las arterias carótidas ni vertebrales. Tampoco hay evidencia de formaciones aneurismáticas, flaps de disección ni signos de trombosis. No se observa alteración en el origen de las arterias coronarias. Placas marginales calcificadas en el arco aórtico y aorta descendente. El tronco de la arteria pulmonar mide 25 mm. Corazón de tamaño normal. Disminución del grosor de la pared anterior apical del VI. Derrame pericárdico leve que no estaba presente previamente. No se identifican linfonodos mediastínicos aumentados de tamaño. Vía aérea principal permeable. No se observa imágenes de condensación ni aparición de nódulos pulmonares sospechosos. Escasas atelectasias subsegmentarias bibasales. Lóbulo ácigos accesorio como variante anatómica. Superficies pleurales sin alteraciones. Esqueleto torácico sin evidencia de lesiones infiltrativas. Cambios degenerativos multisegmentarios de la columna dorsal. Foco de enostosis en el aspecto anteroinferior del cuerpo vertebral de T6, sin cambios.
Impresión: Arteritis de grandes vasos con compromiso de aorta y arterias subclavias, sin variaciones significativas con respecto a estudio previo. Leve dilatación aneurismática de la aorta ascendente, sin cambios. Leve derrame pericárdico que no estaba presente previamente. Ateromatosis calcificada aórtica.